Hallazgos: Vía aérea principal permeable. No se observa focos de condensación. Persisten los nódulos pulmonares bilaterales, el mayor de 8 mm en el segmento basal posterior del lóbulo inferior derecho, que no han variado significativamente de tamaño respecto a estudio previo. No se observa derrame pleural. Grandes vasos mediastínicos de calibre y trayecto conservados. Corazón de tamaño normal. Linfonodos mediastínicos de tamaño normal. Reservorio de quimioterapia en pared torácica anterior izquierda, con catéter con extremo en vena cava superior.
Impresión: Nódulos pulmonares bilaterales de naturaleza indeterminada, estables en tamaño.